Hallazgos:
Árbol traqueo-bronquial principal permeable. Nódulo sólido subpleural de 5 mm en el segmento basal lateral del LII. Nódulo de 3 mm en el segmento basal posterior del lóbulo inferior izquierdo. Pequeños nódulos de morfología poligonal subpleurales a derecha, con aspecto de linfonodo intrapulmonar. No se identifica imágenes de condensación, derrame pleural ni neumotórax. Corazón de tamaño normal. Pericardio sin alteraciones. Grandes vasos mediastínicos de trayecto y calibre normales. Placas ateromatosas calcificadas en el arco aórtico. Linfonodo paracardíaco derecho de 5 mm. Pequeño nódulo hipodenso tiroideo izquierdo de 5 mm. Esqueleto torácico sin lesiones traumáticas ni infiltrativas evidentes. Nódulo suprarrenal derecho sólido de 10 mm.

Impresión:
Pequeños nódulos pulmonares del LII, 9 es indeterminada. Pequeña adenopatía paracardíaca derecha. Nódulo suprarrenal derecho.